INFORME DE TC DE TÓRAX
HALLAZGOS: Árbol tráqueo-bronquial principal permeable. Grandes vasos mediastínicos de trayecto y calibre normal. Pulmones bien insuflados, sin sombras de condensación ni nódulos. En la periferia de la porción mas superior del segmento posterior del lóbulo superior derecho se observa una pequeña bula de 9mm de diámetro. No se evidencian alteraciones a nivel del esternon ni manubrio esternal, como tampoco compromiso traumático del parénquima pulmonar. No se observa derrame pleural. Corazón de tamaño normal.
IMPRESIÓN: Examen sin evidencias de lesion traumatica. Pequeña bula en lóbulo superior derecho